Tomografía computada de tórax
Descripción de hallazgos: Árbol traqueo-bronquial principal permeable. Parénquima pulmonar sin imágenes de condensación. Pequeños nódulos pulmonares de hasta 3 mm bilaterales. No se observa nódulos sospechosos. Quiste pulmonar de 10 mm en el segmento basal posterior del lóbulo inferior izquierdo, inespecífico. Opacidad en banda en el segmento lingular del lóbulo superior izquierdo de aspecto atelectásico. No se observa derrame pleural. Corazón de tamaño normal. Tronco de la arteria pulmonar dilatado hasta 42 mm. Resto de los grandes vasos mediastínicos de trayecto y calibre normales. Linfonodos mediastínicos hasta 10 mm. Esqueleto torácico sin evidencias de lesiones destructivas.
Impresión diagnóstica: Pequeños nódulos pulmonares de aspecto indeterminado. Dilatación del tronco de la arteria pulmonar.